Informe de TC de tórax
Descripción de hallazgos: Árbol traqueo-bronquial principal permeable. No se observan nódulos sospechosos. Nódulo de 3 mm en el segmento anterior del LSD (imagen 47). Nódulo de 4 mm, de base pleural, en el segmento anterior del LSD (imagen 48). Bandas parenquimatosas densas en lóbulos inferiores y lóbulo medio. Superficies pleurales y pericardio sin alteraciones. Corazón de tamaño normal. Grandes vasos mediastínicos de trayecto y calibre normales. No se observan linfonodos mediastínicos aumentados de tamaño. Esqueleto torácico sin lesiones traumáticas ni infiltrativas evidentes.
Impresión: Pequeños nódulos pulmonares de naturaleza indeterminada.